TC de tórax
Hallazgos: Se logra adecuado contraste en tronco de arteria pulmonar, leve artefacto por movimiento. No se observan defectos de llene en tronco arterial pulmonar y principales ramas visualizadas previamente. Oclusión y perdida de calibre de rama subsegmentaria de la arteria para el segmento apical del LSD. Signos de hipertensión pulmonar arterial determinado por aumento de calibre del tronco de la arteria pulmonar, que mide 37 mm de diámetro, asociado a cardiomegalia, con relación VD/VI mayor a 1, con aumento de grosor de la pared del ventrículo derecho. Leve dilatación de arterias bronquiales. Se identifica un drenaje venoso anómalo con llegada a vena cava superior proximal del drenaje apical y otra llegada más distal en vena cava superior del drenaje del restante lóbulo superior y medio derechos. Se observan dos comunicaciones interauriculares, la más craneal entre la desembocadura de la vena cava superior y la aurícula izquierda y la más craneal de tipo ostium secundum, de aproximadamente 17 mm. La vena pulmonar inferior derecha drena en la aurícula izquierda en forma habitual, así como en las venas pulmonares izquierdas. Aorta y vasos supraaórticos de trayecto y calibre normales. No se observa derrame pericárdico. Linfonodos mediastínicos paratraqueal y subcarinales levemente aumentados de tamaño, mide hasta 10 mm de diámetro menor. Vía aérea central permeable. Extensas bronquiectasias quísticas y varicosas panlobulares que predominan en lóbulo medio y el lóbulo superior izquierdo, asociadas a atelectasia del LM. No se observan focos de condensación en parénquima pulmonar. Patrón en mosaico del parénquima pulmonar, más evidente en la adquisición en espiración, con presencia de bronquiectasias en las áreas de mayor radiolúcidez, lo que traduce bronquiolitis constrictiva. Algunos nódulos pulmones con aspecto de impactación mucosa. No se observa derrame pleural ni alteraciones de las superficies pleurales. Hernia hiatal por deslizamiento. No se observan alteraciones del esqueleto óseo.
Impresión: Signos de tromboembolismo pulmonar crónico. Drenaje venoso anómalo del lóbulo superior y medio derechos. Signos de hipertensión arterial pulmonar. Cardiomegalia de predominio cavidades derechas, con presencia de dos comunicaciones interauriculares según lo descrito. Bronquiectasias bilaterales, asociado a signos de bronquiolitis constrictiva. Pequeños nódulos pulmonares, sugerente de impactación mucosa.